TC DE TÓRAX

HALLAZGOS:
Arbol traqueobronquial principal permeable. No se observan imágenes de condensación, derrame pleural ni neumotórax. No se observan linfonodos mediastínicos mayores de 10 mm. Grandes vasos mediastínicos de calibre normal, la aorta ascendente mide 28 mm y el tronco de la arteria pulmonar 24 mm. Corazón de tamaño normal. No se observa derrame pericárdico. Esqueleto óseo torácico sin lesiones.

IMPRESIÓN:
Examen sin hallazgos significativos.